Tomografía computada de tórax

Descripción de hallazgos:
Vía aérea principal permeable de calibre normal, no se observaron focos de condensación. Pequeño nódulos subpleural en el segmento apicoposterior del lóbulo superior izquierdo de 3 mm (imagen 93) y de 4 mm en el segmento basal posterior del lóbulo inferior izquierdo (211). Escasas opacidades en vidrio esmerilado y engrosamiento del intersticio interlobulillar en la periferia de los lóbulos inferiores, mayor a derecha, sin panal ni bronquiectasias por tracción, que persiste en adquisición en prono. Grandes vasos mediastínicos de calibre normal. Corazón de tamaño normal, no se observa derrame pericárdico. No se identificaron adenopatías ni derrame pleural. Sin lesiones óseas de carácter agresivo. Pequeña costilla cervical derecha, como variante anatómica.

Impresión:
Pequeños nódulos pulmonares izquierdos, de naturaleza indeterminada. Signos de enfermedad pulmonar intersticial con patrón indeterminado para neumonía intersticial usual.